Tomografía computada de tórax

Descripción de hallazgos:
Tráquea y bronquios principales permeables. Engrosamiento bronquial bilateral, mayor hacia el lóbulo inferior derecho donde se observan tapones mucosos periféricos. No se observa focos de condensación pulmonar ni tampoco nódulos pulmonares sospechosos. Malformación arterio-venosa pulmonar periférica en el segmento lingular superior (imagen 133), de aproximadamente 11 mm, con aferente arterial pulmonar de 2 mm y con venas eferentes que drenan a la vena pulmonar superior izquierda, mínima dilatación bronquiolar adyacente. No se observa signos de complicación. Pleura y pericardio sin alteraciones. Corazón de tamaño normal. Grandes vasos mediastínicos de trayecto calibre normales. Placas de ateroma parcialmente calcificadas parietales aórticas. No se identifica linfonodos mediastínicos ni hiliares aumentados de tamaño. No se observan lesiones óseas traumáticas ni de aspecto agresivo. Hernia hiatal por deslizamiento, no complicada. Imagen quística simple renal izquierda. Nefrolitiasis derecha no obstructiva, de 5 mm.

Impresión:
Pequeña malformación arteriovenosa pulmonar izquierda periférica, no complicada. Hernia hiatal.